TOMOGRAFÍA COMPUTADA DE TÓRAX

HALLAZGOS:
Vía aérea principal permeable. No se observa focos de condensación ni nódulo pulmonar de carácter sospechoso. Leve derrame pleural bilateral. Grandes vasos mediastínicos permeables y de calibre normal. Algunas placas de ateroma parietales aórticas parcialmente calcificada. Corazón de tamaño normal. Mínima cantidad líquido pericárdico. No se observan adenopatías. Aumento de volumen de las partes blandas en relación al espacio intervertebral T7 - T8, asociado a también aumento volumen de las partes blandas paravertebrales, con extensión al canal raquídeo y erosión de las plataformas vertebrales.

IMPRESIÓN DIAGNÓSTICA:
Hallazgos compatibles con espondilodiscitis dorsal media, según lo descrito. Leve derrame pleural bilateral. Ateromatosis aórtica.